Tomografía computada de tórax

Hallazgos:
Tráquea y bronquios principales permeables, de calibre conservado. Campos pulmonares sin imágenes de condensación. No se identifican nódulos pulmonares mayores de 3 mm. No se observa derrame pleural. Corazón de tamaño normal, sin derrame pericárdico. Grandes vasos mediastínicos de calibre y trayecto conservado. Linfonodos supraclaviculares y retrocrurales bilaterales, que miden hasta 7 mm de diámetro menor, sin cambios. Nódulo tiroideo derecho hipodenso de 7 mm. Reservorio de quimioterapia en pared torácica izquierda, con el extremo de catéter situado en vena cava superior. Esqueleto óseo torácico sin lesiones destructivas.

Impresión:
Examen sin variaciones respecto a estudio previo.